Tomografía computada de tórax
Hallazgos: Árbol traqueo-bronquial principal permeable. Traqueocele pequeño posterolateral derecho. No se observan focos de condensación. Nódulo sólido de 4 mm en el segmento basal lateral del lóbulo inferior derecho (imagen 179). No se observa derrame pleural ni neumotórax. Corazón de tamaño normal. Placas calcificadas en las arterias coronarias. Aorta ascendente de diámetro en el límite superior de la normalidad, mide hasta 39 mm. Resto de los vasos mediastínicos de calibre normal. Como variante de la normalidad, la arteria carótida común izquierda se origina del tronco arterial braquiocefálico. Placas parietales calcificadas en el arco aórtico y origen del tronco arterial braquiocefálico. No se observa linfonodos mediastínicos aumentados de tamaño. Leve espondilosis dorsal. No se observan lesiones de aspecto agresivo en el esqueleto torácico. Defecto en el aspecto posterior del hemidiafragma derecho con ascenso de tejido adiposo hacia el tórax, compatible con hernia de Bochdalek. Tiroides no visualizada.
Impresión: Nódulo en el LID de naturaleza indeterminada que no presentaría cambios. Ateromatosis aortocoronaria y del origen del tronco arterial braquiocefálico. Hernia de Bochdalek derecha.